TC de tórax

Descripción de hallazgos:
Tráquea y calibre normal. Divertículos traqueales. Persisten múltiples bronquiectasias varicosas y saculares bilaterales, de predominio en segmentos del lóbulo superior e inferior pulmonar derecho. No se observa focos condensantes la actualidad. Bandas atelectásicas subsegmentarias bilaterales, sin variación. Persisten signos inflamatorios en bronquiectasias del lóbulo inferior derecho, con engrosamiento de pared asimétrico. Resolución leves cambios inflamatorios en lóbulo superior derecho y lóbulo inferior izquierdo. Pequeño nódulos centrolobulillares en segmento basal posterior ambos lóbulos inferiores, con caracteres enfermedad la vía aérea pequeña. Signos de bronquiolitis constrictiva asociado a menor volumen pulmonar derecho e hiperinsuflación compensatoria del lóbulo superior izquierdo, sin cambios. No se ha agregado derrame pleural. Corazón de tamaño normal. Calcificaciones en arterias coronarias en territorio DA proximal. Arteria pulmonar de calibre normal. Aorta de calibre y trayecto normales. Troncos vasculares supraaórticos de calibres conservados. No se han agregado adenopatías en mediastino. Pequeña hernia hiatal, sin cambios. No se identifican lesiones óseas destructivas.

Impresión diagnóstica:
Bronquiectasias pulmonares bilaterales, mayor en pulmón derecho, con algunos cambios inflamatorios y tapones mucosos, que no han variado significativamente respecto del control previo. No se identifican áreas de condensación en el presente examen. Signos de bronquiolitis constrictiva, sin cambios. Se ha agregado en ateromatosis cálcica coronaria. Resto sin variación.